TC DE TÓRAX
HALLAZGOS: Traquea y bronquios principales permeables. Pulmones adecuadamente insuflados. No observo condensacion o nodulos pulmonares. Superficie pleural lisa, sin derrame. Grandes vasos mediastinicos de trayecto y calibre conservado. Corazon de tamaño normal. Pericardio sin alteraciones. No se observa linfonodos mediastinicos e hiliares aumentados de tamaño .
IMPRESIÓN DIAGNÓSTICA: Examen sin hallazgos de significado patologico.